TC DE TÓRAX

HALLAZGOS:
Árbol traqueo bronquial principal permeable. Escasas secreciones traqueales. Opacidades retractiles de aspecto residual apical bilateral. No se observan imágenes de condensación. Nódulo pulmonar redondeado de 8 mm con calcificación central, en zona baja del segmento apico posterior del LSI (imagen 159), de leve mayor tamaño tamaño que en el año 2016. No se observan otros nódulos sospechosos. Pequeña banda de aspecto atelectásico en base izquierda. Superficies pleurales y pericardio sin alteraciones. Corazón de tamaño normal. Grandes vasos mediastínicos de calibre y trayecto normales. Calcificaciones aortocoronarias. No se observan linfonodos mediastínicos aumentados de tamaño. Espondilosis dorsal multisegmentaria, no se observan otras lesiones en esqueleto torácico.

IMPRESIÓN:
Nódulo pulmonar parcialmente calcificado, que presenta leve aumento de tamaño respecto control previo, de aspecto benigno. Cambios degenerativos de la columna dorsal. Resto del examen sin hallazgos patológicos.